TOMOGRAFÍA COMPUTADA DE TÓRAX
HALLAZGOS: Aorta torácica de calibre aumentado, la aorta ascendente mide hasta 43 mm y la aorta descendente hasta 38 mm. En la aorta descendente, a 4 mm del origen de la arteria subclavia izquierda se identifica un flap de diseccion que se extiende hacia la aorta abdominal. No se observan signos de trombosis en el lumen falso. La arteria carótida común izquierda se origina del tronco braquiocefalico. Leve ateromatosis calcica aortocoronaria. Tronco de la arteria pulmonar de 29 mm de diámetro. Corazón de tamaño normal. No se observa derrame pericardico. Linfonodos mediastínicos de tamaño normal. Árbol traqueo-bronquial principal permeable. Enfisema paraseptal. Atelectasias subsegmentarias en lóbulos inferiores. No se observan nodulos pulmonares mayores a 3 mm. Derrame pleural bilateral leve. Esqueleto torácico sin lesiones.
IMPRESIÓN: Diseccion aortica tipo B de Stanford. Leve ateromatosis aortocoronaria. Leve dilatacion del tronco de la arteria pulmonar. Enfisema paraseptal. Atelectasias subsegmentarias en lóbulos inferiores. Derrame pleural bilateral leve.